Informe de TC de tórax

Descripción de hallazgos:
Tráquea y bronquios principales permeables de calibre conservado. Se observa engrosamiento leve de la pared de los bronquios principales y acentuado del segmentario apical del LSD, este ultimo asociado a estenosis. Múltiples nódulos y masas pulmonares bilaterales, de distribución difusa, predominantemente subpleurales y parahiliares, algunos cavitados, el mayor de ellos ubicado en el segmento superior del lóbulo inferior izquierdo, que mide 38 mm. Resto del parénquima de estructura conservada. Pleura de superficie lisa sin derrame. Grandes vasos mediastínicos de calibre conservado. Arteria subclavia derecha aberrante retroesofagica. El tronco de la arteria pulmonar mide 26 mm. Silueta cardiaca de tamaño conservado. Pericardio sin alteraciones, no identifico derrame pericárdico. Linfonodos mediastínicos, hiliares y parietales normales.

Impresión:
Nódulos pulmonares múltiples, algunos cavitados. En los diagnósticos diferenciales considerar nodulos necrobióticos vs vasculitis.